Informe de TC de tórax

Hallazgos:
Examen técnicamente adecuado, con buena opacificación de la arteria pulmonar y sus ramas. Se observa defecto de llene en la arteria para el lóbulo superior derecho, interlobar derecha y en arteria segmentaria basal posterior derecha Tronco de la arteria pulmonar de calibre normal, mide 27 mm de diámetro. Cámaras cardiacas de tamaño conservado, con relación VD/VI mayor a 1. Grandes vasos mediastínicos sin alteraciones.Arteria aorta ascendente mide 35 mm y la aorta descendente 26 mm. Se identifican placas ateromatosas calcificadas aorticas. No se observan linfonodos mediastínicos aumentados de tamaño. Superficies pleurales y pericardio sin alteraciones. Árbol traqueo-bronquial principal permeable , pequeño traqueocele de 3 mm en el aspecto postero-lateral derecho No imágenes de condensación , atelectasia subsegmetaria en lóbulo medio y en lóbulo superior derecho Se identifica nódulo solido de 3.1 mm en segmento basal antero-medial del LII En segmentos visibles de colon se observan multiples diverticulos sin signos de complicación

Impresión:
Tromboembolismo pulmonar agudo asociado a signos de sobrecarga ventricular derecha Signos de hipertrofia ventricular izquierda. Ateromatosis aortica